Informe de TC de tórax
Hallazgos: Árbol tráqueo-bronquial principal permeable. Se observa tubo endotaqueal a 4 cm de la carina. Grandes vasos mediastínicos de trayecto y calibre normal. La aorta ascendente mide 29mm y la descendente 23 mm. El tronco de la arteria pulmonar mide 24mm. Línea venosa yugular derecha a nivel de la vena cava superior. Se observa derrame pleural bilateral loculado, mayor a derecha, con burbujas de aire en su espesor, asociado a condensación y atelectasia pasiva del lóbulo medio e inferior derecho y del lóbulo inferior izquierdo. Se identifica un tubo pleural ingresando por el hemitórax derecho con su extremo en el aspecto posterolateral de la cavidad pleural ipsilateral. Se visualiza una colección prevertebral de baja densidad, a nivel del tercio superior del esófago que lo desplaza hacia anterior. Linfonodos mediastínicos aumentados de tamaño. Corazón de tamaño normal, con leve derrame pericárdico. Colecciones paracardiacas anteriores alargadas, de pared captante que alcanzan desde la base hasta la altura de la arteria pulmonar. Tubo enteral avanzado hasta el abdomen.
Impresión: Moderado derrame pleural bilateral loculado. Condensación y atelectasia del lóbulo medio y de ambos lóbulos inferiores. Colecciones mediastínicas. Derrame pericárdico leve.